TOMOGRAFÍA COMPUTADA DE TÓRAX

HALLAZGOS:
Vía aérea principal permeable. Algunas secreciones en el lumen del bronquio fuente y bronquio intermediario derecho. Discreto engrosamiento bilateral de las paredes bronquiales. Defectos en la pared anterior de la traquea, en relación al sitio de una traqueostomía previa, con fina membrana a este nivel. No se observan focos de condensación. Nódulos pulmonares de 4 mm en el segmento lateral del lóbulo medio y de 5 mm en el segmento superior del lóbulo inferior derecho. Opacidades en vidrio esmerilado pulmonares bilaterales de distribución en parche, de aspecto hipoventilatorio. Fenómenos atelectásicos basales izquierdos. Derrame pleural laminar izquierdo. No se observa neumotórax. Grandes vasos mediastínicos de trayecto y calibre conservados. Corazón de tamaño normal. Linfonodos mediastínicos de tamaño normal. Moderado enfisema de partes blandas cervical y de pared torácica superior. Leve neumomediastino. Esqueleto óseo torácico sin lesiones destructivas. Catéter central derecho con extremo en tronco venoso braquiocefálico derecho.

IMPRESIÓN:
Pequeños nódulos pulmonares derechos de naturaleza indeterminada. Moderado enfisema de partes blandas cervical y torácico superior y leve neumomediastino. Defecto anterior de la pared traqueal.